HALLAZGOS:
Vía aérea principal permeable. No se observan imágenes de condensación. Algunos nódulos pulmonares bilaterales, el mayor de 6 mm subpleural en el segmento basal anteromedial del lóbulo inferior izquierdo. Opacidad nodular paracisural derecha de 9 mm. Nódulo de 3 mm con broncograma aéreo en el segmento anterior del lóbulo superior izquierdo. No se observa derrame pleural ni neumotórax. Grandes vasos mediastínicos de trayecto y calibre conservados. Corazón de tamaño normal. Linfonodos prevascular, cervical inferior izquierdo y subaórtico de 8 mm. Nódulo hipodenso tiroideo izquierdo de 7 mm. Pequeña hernia hiatal.

IMPRESIÓN DIAGNÓSTICA:
Nódulos pulmonares bilaterales de naturaleza indeterminada. Linfonodos mediastínicos levemente aumentados de tamaño. Nódulo tiroideo izquierdo.